Tomografía computada de tórax
Antecedentes clínicos: Cáncer gástrico. Examen baseline para protocolo RECIST V1.1. Se compara con TC previa del 11/12/2014.
Descripción de hallazgos: Árbol traqueobronquial permeable. No se observan focos de condensación. Severo enfisema centrolobulillar y paraseptal bilateral. Múltiples nódulos sólidos pulmonares de distribución aleatoria bilaterales, la mayoría de ellos no visibles en estudio previo. El nódulo de mayor tamaño en segmento basal lateral del lóbulo inferior izquierdo (imagen 229) mide 14 mm (antes 6 mm). Nódulo de 8 mm en segmento apical de lóbulo superior derecho (imagen 110) (antes 4 mm). Nódulo de 10 mm en segmento anterior del lóbulo superior derecho (imagen 124), no visible en estudio previo. Nódulo de 9 mm en segmento anterior de lóbulo superior izquierdo (imagen 152), no visible en estudio previo. Atelectasias subsegmentarias basales derechas. No se observa derrame pleural. Pericardio sin alteraciones. Corazón de tamaño normal. No hay representación de las venas yugular interna, subclavia proximal ni braquiocefálica izquierdas. Arterias bronquiales dilatadas hasta 4 mm, presentes en examen previo. Linfonodos mediastínicos paratraqueales inferiores bilaterales y subaórticos de hasta 8 mm. Linfonodos cervicales inferiores izquierdos de hasta 10 mm, de menor tamaño que en examen previo. Linfonodos subcarinales parcialmente calcificados. Pequeñas hernias diafragmáticas posteriores bilaterales con contenido adiposo, sin cambios. Ascenso gástrico al tórax. Reservorio de quimioterapia en la región pectoral izquierda con extremo distal en vena cava superior.
Impresión diagnóstica: Nódulos pulmonares bilaterales compatibles con implantes secundarios, algunos de mayor tamaño respecto a estudio previo, y otros no presentes en examen previo. Enfisema pulmonar severo. Signos de trombosis venosa crónica braquiocefálica, yugular y subclavia proximal izquierdas. Dilatación de arterias bronquiales.